TC de tórax
Hallazgos: Árbol tráqueo-bronquial principal permeable. No se observa imágenes de condensación. Nódulos de 5 mm en el segmento ápico posterior del lóbulo superior izquierdo (imagen 30 y 36). Nódulo de 3 mm en el segmento superior del lóbulo inferior izquierdo (imagen 53). No se observa derrame pleural. Pericardio sin alteraciones. Corazón de tamaño normal. Grandes vasos mediastínicos de calibre y trayecto conservado. No se observa linfonodos mediastínicos aumentados de tamaño. Cambios degenerativos vertebrales dorsales. Imagen sugerente de hemangioma en el cuerpo vertebral D10. Se observa otras pequeñas lesiones osteolíticas de aspecto no agresivo.
Impresión diagnóstica: Nódulos pulmonares de aspecto inespecífico. Se sugiere controlar. Imagen sugerente de hemangioma en el cuerpo vertebral D10.